ANTECEDENTES:
Insuficiencia cardíaca con congestiva clase C.

HALLAZGOS:
Vía aérea principal permeable. No se identifican imágenes de condensación ni nódulos pulmonares mayores 5 mm de diámetro. Atelectasias lineales bibasales y disminución de volumen de ambos lóbulos inferiores. Leve engrosamiento de septos interlobulillares en las regiones inferiores y apicales. Derrame pleural bilateral moderado a derecha de leve izquierdo. Pericardio fino. Corazón aumentado de tamaño a expensas de cavidades izquierdas. Válvula protésica en la mitral. Grandes vasos mediastínicos de trayecto habitual. Tronco arteria pulmonar mide 34 mm de diámetro. Ateromatosis calcificada aortocoronaria. Linfonodos mediastínicos de tamaño normal. Cambios degenerativos en columna dorsal. No se observan lesiones óseas traumáticas ni destructivas en el esqueleto torácico. En las zonas visibles del abdomen destaca hígado disminuido de tamaño con bordes lobulados y aumento de tamaño del lóbulo caudado sugerente de daño hepático crónico.

IMPRESIÓN DIAGNÓSTICA:
Signos de edema intersticial. Derrame pleural pulmonar bilateral moderado a derecha y leve izquierda. Cardiomegalia. Aumento de calibre de la arteria pulmonar. Ateromatosis aórtica y coronaria.